TC de tórax
Hallazgos: Traquea y bronquios principales permeables. Campos pulmonares bien expandidos . No hay condensaciones. No hay signos de enfermedad de vía aérea pequeña. No se observa derrame pleural. Aorta toraxica de calibre normal sin disecciones ni engrosamiento de su pared. Corazón de tamaño normal. No hay derrame pericardio .
Impresión diagnóstica: Examen sin alteraciones evidentes.